TC DE TÓRAX

HALLAZGOS:
Se logra adecuado contraste a nivel de arteria pulmonar y ramas segmentarias. No se observan defectos de llene sugerentes de trombos. Arteria pulmonar a nivel de la bifurcación de calibre aumentado, mide 31 mm. Cámaras cardiacas aumentadas de tamaño, sin desviación de septo y con relación VD/VI menor a 1. El ventrículo izquierdo severamente dilatado, mide 84 mm, adelgazamiento apical. Árbol tráqueo-bronquial principal permeable. Grandes vasos mediastínicos de trayecto y calibre normal. Pulmones bien insuflados, con un pequeño foco de condensación en el segmento posterior del LII. Nódulo pulmonar de 3 mm en el segmento apicoposterior del LSI: Nódulo de 5 mm en el segmento lateral del LMD. Nódulo de 5 mm en el segmento basal lateral del LII. No se observa derrame pleural. No se observa linfonodos mediastínicos aumentados de tamaño. Marcapaso bicameral con extremos distales en aurícula y ventrículo derecho. Electrodo epipericárdico en relación a la pared ventricular izquierda.

IMPRESIÓN:
Examen negativo para tromboembolismo pulmonar. Pequeño foco de condensación en el segmento posterior del LII. Cardiomegalia. Severa dilatación del VI. Nódulos pulmonares de aspecto inespecifico.